TC de tórax
Hallazgos: Traquea y bronquios principales permeable. Pulmones adecuadamente insuflados. Han regresado las imágenes de condensación descritas previamente y gran parte del vidrio esmerilado. Enfermedad pulmonar difusa caracterizada por engrosamiento septal interlobulillar, asociado a áreas parcheadas de vidrio esmerilado, retículos intralobulillares predominantemente periféricos, con bronquiectasias y bronquielectasias por tracción. No se observa panalizacion. Nódulo subpleural de 4 mm en el segmento apical del LSD. No se observan linfonodos mediastinicos, hiliares ni parietales aumentados de tamaño. Corazón de tamaño normal. Grandes vasos mediastínicos de trayecto y calibre normal. Calcificaciones parietales aórticas y en arterias coronarias. No se observa derrame pleural ni neumotórax. Estructura ósea sin hallazgos significativos.
Impresión: Enfermedad pulmonar difusa con persistencia de las áreas de fibrosis y regresión de los focos de consolidación y vidrio esmerilado. Nódulo pulmonar de naturaleza indeterminada, sin cambios. Ateromatosis aórtica y coronaria.